INFORME DE TC DE TÓRAX

HALLAZGOS:
Tráquea y bronquios permeables, de calibre normal. Parénquima pulmonar de estructura conservada, sin focos de condensación ni nódulos sospechosos. Superficies pleurales normales, sin derrame. Granuloma calcificado en el lóbulo inferior izquierdo. Grandes vasos de trayecto y calibre conservado. Corazón de tamaño normal. Pericardio sin alteraciones. Linfonodos hiliares y mediastínicos de tamaño normal. Timo aumentado de tamaño con aspecto de una hiperplasia. No se identifica lesiones óseas.

IMPRESIÓN DIAGNÓSTICA:
Examen sin hallazgos sugerentes de diseminación secundaria en el tórax.